TC DE TÓRAX
HALLAZGOS: Vía aérea principal permeable. No se observa focos de condensación ni nódulos pulmonares sospechosos. Superficies pleurales y pericardio sin alteraciones. Corazón de tamaño normal. Grandes vasos mediastínicos de espesor y calibre normal. Ateromatosis aórtica y en arterias coronarias. No se observa adenopatías mediastínicas. No se identifican lesiones óseas traumáticas ni destructivas.
IMPRESIÓN DIAGNÓSTICA: Examen sin hallazgos sugerentes de diseminación en el tórax. Ateromatosis aórtica y en arterias coronarias.